Hallazgos: Compromiso pulmonar difuso caracterizado por enfisema, aumento de la densidad en vidrio esmerilado de predominio periférico, y numerosos nódulos pulmonares bilaterales, de ubicación preferentemente periférica, los de mayor tamaño corresponden a nódulos de 7 mm basal anterior, y de 8 mm basal lateral del lóbulo inferior derecho. Extensa calcificación del arco aórtico y de las arterias coronarias. No observo alteraciones pericárdicas. No observo adenopatías.
Impresión diagnóstica: Enfisema moderado y elementos de neumonia insterticial descamativa. Múltiples nódulos pulmonares, los de mayor tamaño en el lóbulo inferior derecho.